Informe de TC de tórax
Hallazgos: Arbol tráqueo bronquial principal de calibre conservado, permeable. Pulmones adecuadamente insuflados, sin focos de condensación ni nódulos mayores a 3 mm. Bandas atelectásicas en el lóbulo superior derecho, lóbulo medio y lóbulo inferior izquierdo. Superficie pleural lisa, sin derrame. Corazón de tamaño conservado. No se observan alteraciones en pericardio. Grandes vasos mediastínicos de calibre y trayecto conservado. Discreta disminución de tamaño de las adenopatías mediastínicas e hiliares bilaterales.
Impresión diagnóstica: Adenopatías mediastínicas e hiliares, con leve disminución de su tamaño.